INFORME DE TC DE TÓRAX

DESCRIPCIÓN DE HALLAZGOS:
Árbol traqueobronquial principal permeable. Nódulos pulmonares en seguimiento sin cambios significativos: en lóbulo inferior derecho (imágenes de 200 y 210 ) y en lóbulo inferior izquierdo (imágenes 181, 183, 187 y 210). No han aparecido nuevos nódulos. Retículo subpleural paravertebral derecho asociada a bronquiectasias por tracción adyacentes a cambios degenerativos de la columna dorsal, sin cambios. Superficies pleurales y pericardio sin alteraciones. Aorta torácica trayecto y calibre conservado. Placas de ateroma en la pared aórtica y arterias coronarias. Arteria pulmonar de calibre conservado. Corazón de tamaño normal. No se observan adenopatías mediastínicas o hiliares. Pequeño linfonodo epipericárdico derecho de 4 mm, sin cambios. Esqueleto torácico sin lesiones óseas destructivas.

IMPRESIÓN DIAGNÓSTICA:
Nódulos pulmonares estables. Ateromatosis aortocoronaria.